HALLAZGOS: Árbol tráqueo-bronquial principal permeable. Opacidades reticulares de distribución difusa con algunas areas de panalización y bronquiectasias por tracción asociado a enfisema. Extenso focos de vidrio esmerilado, de distribución difusa, con predominio en lóbulos superiores. Masa homogénea, de contornos bien definidos de 4.1 x 5.7 cm en segmentos basal posterior y lateral de LII. No se observa derrame pleural. Conglomerado de adenopatía hiliares izquierdas. Linfonodos mediastínicos prominentes, que miden hasta 10 mm. Grandes vasos mediastínicos de trayecto y calibre normal. Corazón aumentado de tamaño.
IMPRESIÓN DIAGNÓSTICA: Enfermedad pulmonar difusa con elementos de fibrosis asociado a enfisema. Focos de vidrio esmerilado que pueden estar en el contexto de exacerbación de enfermedad de base o compromiso infeccioso. Masa pulmonar izquierda de aspecto neoplásico Adenopatías hiliares izquierdas. Cardiomegalia.